INFORME DE TC DE TÓRAX

ANTECEDENTES CLÍNICOS:
Neoplasia pulmonar. Dolor torácico. Se compara con tomografía del 3 de julio de 2018.

DESCRIPCIÓN DE HALLAZGOS:
Tráquea y bronquios permeables. La lesión nodular del lóbulo inferior izquierdo ha aumentado de tamaño, medía 22 mm en estudio previo y mide 27 mm en este control. No se han agregado otras lesiones pulmonares. Enfisema pulmonar imágenes reticulares sin cambios. Cambios secundarios a pleurodesis izquierda. Se ha desarrollado un leve derrame pleural que se dispone en la región posterior. Aorta torácica y arteria pulmonar de calibre conservado. Corazón de tamaño normal. Adenopatías hiliares e intrapulmonares izquierdas que no estaban presenten en el estudio previo. Estructura ósea sin lesiones destructivas o infiltrativas. En particular la pared torácica izquierda no se observan signos de invasión o lesiones óseas.

IMPRESIÓN:
Aumento de tamaño de la lesión nodular pulmonar izquierda. Leve derrame pleural izquierdo. Adenopatías hiliares e intrapulmonares izquierdas.